TC DE TÓRAX
HALLAZGOS: Tráquea y bronquios principales permeables. Discreta irregularidad de las paredes de bronquios segmentarios del lóbulo superior derecho discretamente dilatados. Escasas imágenes de enfisema pulmonar y patrón de atenuación en mosaico. Densidades lineales de aspecto residual en el segmento apico posterior del lobulo superior izquierdo. Importante dilatación de la vascularización pulmonar en forma difusa, mayor en las regiones centrales. El diámetro del tronco de la pulmonar es de 3.7 cm. Defecto de llenado periférico en rama del lobulo superior derecho. Adyacente a el se observa un defecto de llenado central. Defecto de llenado central en rama segmentaria basal del lobulo inferior derecho. No se observa dilatación de las cavidades cardiacas derechas. Leve derrame pericárdico. Importante dilatación de arterias bronquiales. Glándula tiroides aumentada de tamaño, con nódulos en su espesor, el mayor de ellos de 2.6 cm, ubicado en el lóbulo derecho. Ateromatosis de arterias coronarias y de aorta. Derrame pleural bilateral
IMPRESIÓN: Hallazgos compatibles con tromboembolismo pulmonar cronico, con evento agudo sobreagregado. Hipertensión pulmonar. Enfisema pulmonar leve. Derrame pleural bilateral.